Hallazgos: Pulmones hipoinsuflados. Árbol tráqueo-bronquial principal permeable con secreciones luminales. Leve opacidad en vidrio esmerilado basal posterior que impresiona estar en el contexto de hipoinsuflación pulmonar. Pulmones hipoinsuflados sin imágenes de condensación. No se identifican nódulos en los segmentos visualizables. Atelectasias subsegmentarias basales izquierdas. No se observa derrame pleural. No se observa linfonodos mediastínicos aumentados de tamaño. Corazón de tamaño normal. Grandes vasos mediastínicos de trayecto y calibre normal. Imagen focal lítica de 9 mm en el cuerpo vertebral de T2 con márgenes escleróticos, de aspecto no agresivo.
Impresión: Opacidad en vidrio esmerilado asociado a finas bandas atelectásicas basales bilaterales, hallazgos que impresionan estar en el contexto de hipoinsuflación pulmonar. Imagen lítica del cuerpo vertebral de T2 de aspecto no agresivo.